Informe de TC de tórax

Hallazgos:
Árbol tráqueo bronquial principal permeable. Pulmones adecuadamente insuflados. No se observan nódulos sospechosos ni focos de condensación. Opacidad en banda lingular izquierda de aspecto atelectásico. Superficies pleurales y pericardio sin alteraciones. Corazón de tamaño normal. Calcificaciones coronarias. Tronco de la arteria pulmonar de calibre en el límite normal superior. Aorta de calibre normal. Ateromatosis cálcica aórtica y de vasos supraaórticos. No se observa linfonodos mediastínicos aumentados de tamaño. Algunos calcificados paratraqueales derechos. Vía venosa central con extremo distal en aurícula derecha.

Impresión diagnóstica:
Ateromatosis cálcica aórtica, de vasos supraaórticos y de las coronarias.